Hallazgos:
Árbol traqueo-bronquial principal permeable. Broncoceles del bronquio fuente izquierdo. No se observa foco de condensación ni nódulos sospechosos. Quiste pulmonar del lóbulo superior izquierdo sin cambios. Superficie pleural y pericardio sin alteraciones. Corazón de tamaño normal. Grandes vasos mediastínicos de calibre y trayecto normales. Ateromatosis calcificada aórtica. No se observa linfonodos mediastínicos aumentados de tamaño. Catéter venoso central yugular interno derecho con reservorio en región pectoral superior derecha y extremo distal en vena cava superior. Secuelas de fracturas costales anteriores derechas. No se observa lesiones traumáticas infiltrativas.

Impresión diagnóstica:
Examen sin evidencia de diseminación intratorácica de primario conocido.